TC de tórax

Hallazgos:
Se logra adecuado contraste a nivel de arteria pulmonar y ramas segmentarias. No se observan defectos de llene sugerentes de trombos. Arteria pulmonar aumentada de calibre a nivel de la bifurcación, midiendo hasta 42mm. de diámetro. Cámaras cardiacas aumentadas de tamaño, sin desviación de septo y con relación VD/VI menor a 1. Reflujo de contraste a venas hepaticas. Aumento de tamaño de ambas aurículas, mayor a derecha, desviación izquierda del septo IA. Árbol tráqueo-bronquial principal permeable. Grandes vasos mediastínicos de trayecto normal. Aorta tortuosa, con calcificaciones en su pared. Pulmones hipoinsuflados, sin imágenes de condensación ni nódulos. Leve derrame pleural bilateral. No se observan linfonodos mediastínicos aumentados de tamaño. Cortes abdominales muestran higado de contornos nodulares y calcificaciones esplenicas. Derrame pericardico con un espesor de hasta 28 mm.

Impresión:
Examen negativo para tromboembolismo pulmonar. Derrames pleural bilateral y pericárdico. Cardiomegalia, signos de hipertensión pulmonar y reflujo tricuspideo.